TC DE TÓRAX
HALLAZGOS: Árbol traqueo - bronquial principal permeable. Persisten las opacidades en vidrio esmerilado y reticulares de predominio basal y periférico, con algunas bronquiolectasias por tracción y otros focos de vidrio esmerilado parcheados lóbulos superiores, constituyendo un patrón de atenuación en mosaico, sin cambios con respecto a estudio previo. No se observan focos de condensación ni nódulos pulmonares de aspecto. No se observa derrame pleural ni pericárdico. Grandes vasos mediastínicos de calibre normal. Ateromatosis aórtica. No se observan linfonodos mediastínicos aumentados de tamaño. No se identifican lesiones óseas de aspecto agresivo.
IMPRESIÓN: Enfermedad pulmonar difusa inconsistente con UIP, sin cambios significativos.